Antecedentes clínicos de obs adenocarcinoma esofágico. Hallazgos Tráquea y bronquios de calibre normal, permeables. No se identifican lesiones nodulares pulmonares ni áreas de condensación. No se observa derrame pleural. Corazón de tamaño normal. Arteria pulmonar de calibre conservado. Aorta de calibre y trayecto normales. Engrosamiento parietal de esófago distal de 13 mm de espesor, con una extensión cefalocaudal de 4.9 cm. Pequeña adenopatía periesofágica redondeada adyacente de 6 mm con alteración en la impregnación. No se identifica otras mediastínicas. Pared del tórax sin lesiones. No se identifican lesiones óseas.

IMPRESIÓN:
Engrosamiento parietal del esófago distal que probablemente corresponda a lesión primaria de acuerdo a antecedentes clínicos. Pequeña adenopatía periesofágica adyacente.